TC de tórax
Antecedentes clínicos: Leucemia mieloide aguda. Neutropenia. Tos.
Descripción de hallazgos: Tráquea y bronquios permeables, y calibre normal. Signos de enfermedad pulmonar intersticial caracterizado por opacidades lineales e interfases irregulares de predominio cortical y periférico. Escasas bronquiectasias por tracción. No se observa panalización. En la base hemitórax izquierdo se observan focos de ocupación del espacio aéreo de ubicación peribronquial, más destacado en el segmento basal anteromedial, que pueden estar en contexto de uncompromiso infeccioso a este nivel. No se observa derrame pleural. Grandes vasos del mediastino de trayecto y calibre normal. Placas de calcio la pared aórtica y arterias coronarias. Corazón de tamaño normal. No se observan adenopatías hiliares o mediastínicas. No se observan lesiones óseas.
Impresión: Enfermedad pulmonar intersticial. Focos de relleno alveolar peribronquial en la base hemitórax izquierdo que pueden corresponder a un compromiso infeccioso. Aterosclerosis aórtica y coronaria.